Informe de TC de tórax
Hallazgos: Árbol tráqueo-bronquial principal permeable. Grandes vasos mediastínicos de trayecto y calibre normales. Pulmones sin imágenes de condensación. Nódulo poligonal de 5 mm en lóbulo medio (imagen 100) y nódulo cisural izquierdo de 4 mm (imagen 79) con aspecto de linfonodos intrapulmonares. Algunas imágenes nodulares periféricas bilaterales menores de 3 mm, mayor en lóbulos superiores. No se observa derrame pleural. No se observan linfonodos mediastínicos aumentados de tamaño. Corazón de tamaño normal. Calcificaciones en arterias coronarias.
Impresión diagnóstica: Pequeños nódulos pulmonares de naturaleza indeterminada. Ateromatosis coronaria.